TC de tórax

Descripción de hallazgos:
Examen limitado parcialmente por hipoinsuflación pulmonar. Vía aérea principal permeable. No se identifica imágenes de condensación ni nódulos sospechosos. Engrosamiento pleural parcialmente calcificado en el aspecto basal lateral derecho inespecífico, posiblemente cicatricial. No se identifica derrame pleural. Grandes vasos mediastínicos de calibre y trayecto conservados. Ateromatosis calcificada aórtica y de ramas supraaórticas. Corazón de tamaño normal. Gruesa calcificación en el plano del anillo mitral. Calcificaciones en vasos coronarios. No se identifica derrame pericárdico. No se observan adenopatías mediastínicas. Fractura antigua del segundo arco costal anterior derecho. Leve acuñamiento anterior del cuerpo vertebral de L1. Nódulos tiroideos izquierdos de hasta 8 mm. Cálculos calcificados intravesiculares. Imagen hipodensa de 18 mm en el polo superior renal izquierdo pudiera corresponder a un quiste.

Impresión diagnóstica:
Ateromatosis calcificada aortocoronaria y de vasos supraaórticos Esclerosis del plano anular mitral. Nódulos tiroideos izquierdos. Colelitiasis